Informe de TC de tórax
Hallazgos: Vía aérea principal permeable. Focos de vidrio esmerilado periféricos bilaterales, algunos de morfología redondeada, que comprometen todos los lóbulos pulmonares, con predominio en regiones basales. No se observa focos de condensación ni derrame pleural, tampoco neumotórax. Grandes vasos mediastínicos de calibre normal. Corazón de tamaño normal, no se observa derrame pericárdico. No se identifican adenopatías ni lesiones óseas de carácter agresivo. Acuñamiento anterior del cuerpo vertebral L1, de aspecto degenerativo. Lesiones quísticas en el seno renal izquierdo, posiblemente quistes parapiélicos.
Impresión: Hallazgos pulmonares altamente sugerentes de neumonía por Covid 19.